Informe de TC de tórax

Descripción de hallazgos:
Traquea y bronquios fuentes permeables. Ocupación por material hipodenso de bronquios basales del lóbulo inferior izquierdo. Extenso derrame pleural izquierdo, sin signos de loculación, con realce lineal de las hojas pleurales hacia el seno costofrenico. Foco de condensación atelectásico que compromete al lóbulo inferior izquierdo, con tres imágenes hipodensas y tumefactas en su interior, que realzan con el medio de contraste, miden 14, 19 y 41mm. respectivamente. Grandes vasos mediastínicos de trayecto y calibre normal. Placas ateromatosas calcificadas aórticas. No se observa linfonodos mediastínicos aumentados de tamaño. Linfonodos calcificados hiliares derechos. Corazón aumentado de tamaño, con crecimiento biauricular. No se observa derrame pericárdico. Marcapasos unicameral con electrodo en ventrículo derecho.

Impresión:
Extenso derrame pleural izquierdo, asociado a atelectasia del lóbulo inferior izquierdo, imágenes compatibles con dos nódulos y una masa en su espesor. Cardiomegalia. Ateromatosis cálcica de la aorta.